TOMOGRAFÍA COMPUTADA DE TÓRAX
HALLAZGOS: Árbol traqueo-bronquial principal permeable. Persisten las áreas en vidrio esmerilado peribroncovascular evidenciadas en lóbulos inferiores. Nódulo sólido de 3 mm en segmento basal posterior del LID, sin cambios (imagen 96). Nódulo sólido de 4 mm con imagen aérea en su interior, en segmento superior del LID, sin cambios (imagen 88). Linfonodos mediastínicos y del ligamento gastrohepático y periportal sin cambios. Superficies pleurales y pericardio sin alteraciones. Corazón de tamaño normal. Calcificaciones en arterias coronarias. Grandes vasos mediastínicos de trayecto y calibre normales. Esqueleto torácico sin lesiones.
IMPRESIÓN: Nódulos pulmonares estables en tamaño. Persistencia de las zonas de atenuación en vidrio esmerilado en los lóbulos inferiores, compatible con enfermedad intersticial, sin caracteres de especificidad. Por el antecedente de tabaquismo, podrían traducir zonas de neumonia descamativa. Adenopatías mediastínicas estables.